Hallazgos:
Árbol traqueo bronquial principal de calibre normal y permeable. Leve derrame pleural bilateral asociado a atelectasia pasiva de ambos lóbulos inferiores, sin cambios. No han aparecido imágenes de condensación. Los nódulos pulmonares descritos no presentan variaciones. No han aparecido nuevos nódulos. Persiste el leve neumomediastino asociado a enfisema subcutáneo en la pared torácica anterior. Linfonodos mediastínicos menores a 10 mm. Corazón de tamaño normal con leve derrame pericárdico. Grandes vasos del mediastino de calibre normal.